Hallazgos: Tráquea y bronquios de calibre normal, permeables. No se identifica lesiones nodulares pulmonares sospechosos ni áreas de condensación. No se identifica derrame pleural. Corazón de tamaño normal. Arteria pulmonar de calibre conservado. Aorta de calibre normal, con placas de ateroma escasas hipodensas parietales. No se identifica adenopatías mediastínicas ni axilares. No se definen lesiones óseas de carácter destructivo. Leve acuñamiento anterior del cuerpo vertebral de T11.
Impresión: Sin hallazgos significativos.